Informe de TC de tórax

Descripción de hallazgos:
Examen técnicamente adecuado, con buena opacificación de la arteria pulmonar y sus ramas. No se observan defectos de llene en el árbol arterial pulmonar compatibles con trombos. Tronco de la arteria pulmonar de 38 mm de diámetro. Aumento global del tamaño cardiaco. Leve derrame paricárdico. Calcificaciones coronarias y en el plano valvular aórtico. No se observa derrame pericárdico. Ateromatosis de la aorta ascendente y descendente, el arco aórtico y vasos supraaórticos. Adenopatías prevasculares y paratraqueales inferiores de hasta 15 mm. Derrame pleural bilateral de moderada cuantía a izquierda y leve a derecha. Árbol traqueo-bronquial principal permeable. Enfisema centrolobulillar confluente y paraseptal sustancial. Panalización de distribución subpleural y basal bilateral, asociado patrón reticular, mayor de las bases. Condensación - atelectasia de la base pulmonar izquierda. Atelectasia pasiva basal izquierda. Espondilosis dorsal. Fracturas costales múltiples izquierdas de aspecto no reciente. Quiste renal derecho parcialmente calcificado. Nódulo denso del polo superior del riñón izquierdo. Hígado de contornos micronodulares.

Impresión:
Examen sin evidencias de tromboembolismo pulmonar. Enfisema centrolobulillar y paraseptal. Imágenes en panal y reticulares, compatibles con enfermedad pulmonar intersticial con patrón inespecífico. Estos hallazgos imagenológicos no son sugerentes de Neumonía COVID 19. Condensación - atelectasia de la base pulmonar izquierda. Cardiomegalia. Dilatación de la arteria pulmonar. Derrame pleural bilateral. Quiste renal derecho parcialmente calcificado. Nódulo denso del polo superior del riñón izquierdo. Hallazgos sugerentes de daño hepático crónico.